TC de tórax
Hallazgos: Vía aérea principal permeable. Pulmones disminuidos de volumen. Engrosamiento septal liso bilateral asociado tenues opacidades en vidrio esmerilado de distribución parcheada y de predominio en ambos lóbulos inferiores y língula. Esto se acompaña de un fino retículo periférico y algunas bronquiolectasias por tracción en los lóbulos inferiores. No se observa panalización. Banda parenquimatosa asociada a bronquiectasias de aspecto cicatricial en el segmento anterior del LSD. No se observa imágenes de condensación ni nódulos pulmonares sospechosos. Superficies pleurales y pericardio sin alteraciones. Derrame pleural laminar izquierdo. Corazón aumentado de tamaño, con crecimiento de la aurícula izquierda. Calcificaciones coronarias. Grandes vasos mediastínicos de trayecto normal. El tronco de la arteria pulmonar mide 32 mm de diámetro aproximadamente. Ateromatosis cálcica en el arco aórtico y ambas arterias carótidas comunes. No se observa linfonodos mediastínicos aumentados de tamaño. Esqueleto torácico sin lesiones traumáticas ni infiltrativas evidentes. Calcificación en el cuerpo pancreático, inespecífica.
Impresión diagnóstica: Signos de enfermedad pulmonar intersticial, con algunos elementos de fibrosis, con patrón de posible UIP. Derrame pleural laminar izquierdo. Dilatación del tronco de la arteria pulmonar que puede estar en contexto de hipertensión pulmonar. Cardiomegalia. Ateromatosis cálcica aortocoronaria y arterias carótidas comunes.